Tomografía computada de tórax

Descripción de hallazgos:
Árbol traqueo-bronquial principal permeable. No se observan focos de condensación. La mayoría de los nódulos del estudio previo no se observan. Actualmente se visualiza un nódulo sólido de 4 mm del segmento superior del LII (imagen 148), de 3 mm en el segmento posterior del LSD (imágenes 102 y 118) y de 3 mm en el segmento apicoposterior del LSI (imagen 54). Nódulo de 4 mm segmento apicoposterior del LSI (imagen 73). Superficies pleurales y pericardio sin alteraciones. Corazón de tamaño normal. Leve derrame pericárdico sin variaciones. Grandes vasos mediastínicos de trayecto y calibre conservado. Placas calcificadas en arco y aorta descendente. No se observan linfonodos mediastínicos mayores a 10 mm. Pequeña hernia hiatal por deslizamiento. Esqueleto torácico sin lesiones de aspecto agresivo ni infiltrativo.

Impresión:
Pequeños nódulos pulmonares inespecíficos. Ateromatosis cálcica aortica.